Informe de TC de tórax
Descripción de hallazgos: Se aprecia importante disminución de las opacidades pulmonares reticulares y en vidrio esmerilado que comprometían ambos campos pulmonares. Importante ascenso de las cúpulas diafragmáticas, con imágenes de condensación en el parénquima pulmonar adyacente a ellas , que posiblemente corresponden a fenómenos atelectásicos o focos neumónicos en organización, esto último dado que se asocian a distorsión y dilatación de estructuras bronquiales. El derrame pleural laminar a izquierda se ha resuelto. No se han agregado nuevos focos de condensación. El árbol tráqueo bronquial principal se observa permeable. Numerosos linfonodos mediastínicos, algunos de ellos han disminuído de tamaño en relación a control previo.